TC DE TÓRAX

HALLAZGOS:
La arteria pulmonar y sus ramas presentan adecuada opacificación tras la administración de medio de contraste. No se identifica defectos de llenado sugerentes de trombos en ramas pulmonares. El tronco de la arteria pulmonar mide 24 mm de diámetro. La aorta torácica y sus ramas se observan permeables y de adecuado calibre. Corazón de tamaño conservado. No se identifica derrame pericárdico. No se observa linfonodos mediastínicos mayores de 10 mm de diámetro. Tráquea y bronquios principales permeables. No se identifica focos de condensación en el parénquima pulmonar así como tampoco derrame pleural.

IMPRESIÓN DIAGNÓSTICA:
Examen negativo para TEP.